TC de tórax

Hallazgos:
Vía aérea principal permeable. No se observa focos de condensación ni nódulos pulmonares de carácter sospechoso. Tampoco signos de enfermedad pulmonar intersticial. Escaso vidrio esmerilado en región medial y anterior de los lóbulos inferiores, sin engrosamiento septal ni dilatación bronquial, inespecífico. Pequeños nódulos calcificados pulmonares derechos, benignos. Superficie pleural lisa, sin derrame. Grandes vasos mediastínicos de calibre normal. Corazón de tamaño normal, no se observa derrame pericárdico. Calcificaciones en arterias coronarias. Linfonodos mediastínicos normales, tenuemente calcificados. Sin lesiones óseas de carácter agresivo. Calcificaciones en ambos senos renales, no obstructivas, la mayor a izquierda de 13 mm.

Impresión diagnóstica:
Ateromatosis coronaria. Nefrolitiasis bilateral.